TC de tórax

Hallazgos:
Vía aérea principal permeable. No se observa focos de condensación ni nódulos pulmonares sospechosos. No se observa derrame pleural. Superficie pleural lisa. Grandes vasos mediastínicos permeables y de calibre conservado. Escasas calcificaciones parietales aórticas y en troncos supraaórticos. Corazón de tamaño normal. Calcificaciones coronarias. Linfonodos mediastínicos de tamaño normal. Esqueleto torácico sin lesiones infiltrativas.

Impresión diagnóstica:
Sin evidencias de diseminación secundaria. Ateromatosis aortocoronaria.